Tomografía computada de tórax

ANTECEDENTES: Lesión expansiva lumbar ¿glioma? ¿metástasis? HALLAGOS: Vía aérea traqueo-bronquial permeable. No se observan imágenes de condensación o nodulares mayores a 3 mm. Superficies pleurales y pericardio sin alteraciones. Corazón de tamaño normal. Grandes vasos mediastínicos de calibre y trayecto normales. Calcificaciones en la pared del arco aortico. El tronco de la arteria pulmonar mide 21 mm y la aorta ascendente mide 28 mm. No se observan linfonodos mediastínicos mayores a 10 mm. Esqueleto torácico sin lesiones destructivas.

Impresión:
Sin evidencias de lesión neoplásica torácica.